Antecedentes clínicos de Obs metástasis pulmonares. Tu de colon. Hallazgos. Tráquea y bronquios permeables, de paredes engrosadas. Bronquiectasias cilíndricas bilaterales de predominio basal. Enfisema pulmonar de predominio paraseptal. Retículo subpleural bibasal asociado a vidrio esmerilado y a algunas bronquiolectasias por tracción. Imágenes cistoídeas aéreas agrupadas subpleurales en los segmentos superiores de los lóbulos inferiores, que no es posible determinar si corresponden a áreas de enfisema o panal. Patrón micronodular pulmonar bilateral de distribución perilinfática, de predominio superior y a derecha. Algunos nódulos sólidos bilaterales, el mayor a 60 la cisura mayor izquierda de 6 mm. Pequeños nódulos calcificados bilaterales. Linfonodos mediastínicos paratraqueales inferiores derechos, subcarinales e hiliares bilaterales calcificados, que determinan leve disminución de calibre proximal de los bronquios principales. No se observa derrame pleural. Corazón de tamaño normal. Grandes vasos mediastínicos de calibre normal. Calcificaciones aórticas y arterias coronarias. No se identifica lesiones óseas destructivas. Desviación dextroconvexa la columna dorsal. Fusión de vértebras D2 y D3.

Impresión:
Hallazgos compatibles con silicosis. Algunos nódulos pulmonares sólidos bilaterales, de naturaleza indeterminada. Enfisema y fibrosis pulmonar. Ateromatosis aortocoronaria.